TC de tórax
Hallazgos: Atelectasia pasiva del lóbulo inferior izquierdo y del segmento lingular inferior del lóbulo superior izquierdo. Opacidades en vidrio esmerilado del segmento ápico posterior y lingular del lóbulo superior izquierdo. No se observan nódulos mayores a 5 mm. Moderado a severo derrame derrame pleural izquierdo. Engrosamiento y aumento del realce de la pleura visceral y ipsilateral. Pericardio sin alteraciones. Corazón de tamaño normal.Grandes vasos mediastínicos de trayecto y calibre normales.No se observan linfonodos mediastínicos aumentados de tamaño.Fractura antigua con signos de consolidación del octavo y noveno arco costal posterior izquierdo.
Impresión: Opacidades en vidrio esmerilado en el lóbulo superior izquierdo que impresionan estar en contexto de edema, menos probable cuadro inflamatorio-infeccioso. Atelectasia pasiva del lóbulo inferior izquierdo Fractura antigua del octavo y noveno arco costal posterior izquierdo